INFORME DE TC DE TÓRAX

DESCRIPCIÓN DE HALLAZGOS:
Ascenso del hemidiafragma derecho. Vía aérea principal permeable. No se observa imágenes de condensación. Enfisema centrolobulillar bilateral leve. Atelectasia parcial del lóbulo medio y atelectasias subsegmentarias de los lóbulos inferiores. Nódulo pulmonar subpleural de 4 mm en el segmento apical del lóbulo superior derecho y nódulo de 3 mm en el segmento basal anterior del lóbulo inferior derecho. No se observa derrame pleural. Grandes vasos mediastínicos permeables y de calibre conservado, con placas de ateroma parcialmente calcificadas parietales aórticas y en troncos supraaórticos. Corazón de tamaño conservado. Calcificaciones en arterias coronarias. Linfonodos cervicales inferiores izquierdos y paracardíacos derechos de hasta 13 mm. Linfonodos retrocrurales derechos.

IMPRESIÓN:
Pequeños nódulos pulmonares derechos de naturaleza indeterminada. Linfonodos cervicales inferiores izquierdos, paracardíacos derechos y retrocrurales derechos aumentados de tamaño. Enfisema pulmonar leve. Ateromatosis cálcica aórtica, de troncos supraaórticos y arterias coronarias.